Tomografía computada de tórax

Hallazgos:
Ascenso del hemidiafragma derecho. Árbol tráqueo-bronquial principal permeable. Engrosamiento de las paredes bronquiales sin cambios. No se observa imágenes de condensación ni nódulos de aspecto sospechoso. Quiste pulmonar aislado de 11 mm en segmento ápico-posterior izquierdo, sin cambios. Superficies pleurales y pericardio sin alteraciones. No se observa derrame. Corazón de tamaño normal. Dilatación de aorta ascendente, mide 42 mm, sin cambios. Restantes grandes vasos mediastínicos de trayecto y calibre normal. Ateromatosis coronaria. No se observa linfonodos mediastínicos mayores de 10 mm. No se observa lesiones óseas destructivas. Quiste hepático izquierdo, sin cambios.

Impresión diagnóstica:
Engrosamiento de las paredes bronquiales, sin cambios. Dilatación de la aorta ascendente, sin variaciones. Ateromatosis coronaria.